HALLAZGOS: Dos catéteres yugulares derechos con extremo distal en aurícula derecha. Tubo traqueal con extremo distal a 11mm de la carina. Árbol tráqueo-bronquial principal permeable. Grandes vasos mediastínicos de trayecto y calibre normal. Pulmones bien insuflados. Focos de condensación atelectásicos en segmentos basales de ambos lóbulos inferiores. Leve derrame pleural bilateral. No se observa linfonodos mediastínicos aumentados de tamaño. Corazón de tamaño normal. Sonda enteral con extremo distal en abdomen.
IMPRESIÓN: Focos de condensación atelectásicos en ambos lóbulos inferiores. Leve derrame pleural bilateral.